Informe de TC de tórax

Descripción de hallazgos:
Vía aérea principal permeable. No se observan focos de condensación ni nódulos pulmonares sospechosos. No se observa derrame pleural. Grandes vasos mediastínicos de calibre y trayecto conservados. Corazón de tamaño normal. Linfonodos mediastínicos de tamaño normal. Cambios post quirúrgicos en esófago distal. Reservorio en pared torácica anterior izquierda con catéter con extremo en vena cava superior. Imagen focal nodular esclerótica de 6 mm en cuerpo vertebral T8 y leve aumento de densidad del cuerpo vertebral T2.

Impresión diagnóstica:
Imágenes focales escleróticas óseas dorsales según lo descrito, sospechosas de implantes secundarios.